Descripción de hallazgos:
Vía aérea principal permeable. No se observa focos de condensación. Nódulos pulmonares sólidos múltiples (en número mayor a 20) bilaterales, de distribución aleatoria, de distintos tamaños, los mayores en las bases, de hasta 8 mm en el segmento basal lateral del lóbulo inferior izquierdo (159). Glándula tiroides levemente aumentada de tamaño, con pequeños nódulos hipodensos. Grandes vasos mediastínicos permeables y de calibre normal. Placas de ateroma calcificadas y no calcificadas aórticas. Corazón de tamaño normal, no se observa derrame pericárdico. Pequeña hernia hiatal por deslizamiento. Superficie pleural lisa, sin derrame. No se observaron adenopatías hiliares ni mediastínicas. En el espesor del tejido mamario derecho se observa un nódulo de contorno lobulado con captación periférica de aproximadamente 22 x 21 mm, asociado a otro nódulos más pequeños de similares características adyacentes. Adenopatía axilar de 18 mm, con características similares al nódulo mamario antes descrito. Otros linfonodos axilares derechos menores de 10 mm. Algunas imágenes redondeadas hipodensas pequeñas en el cuerpo esternal y cuerpos vertebrales, inespecíficas.

Impresión diagnóstica:
Nódulo mamario derecho de aspecto neoplásico, asociado a adenopatía axilar ipsilateral y nódulos pulmonares bilaterales, de aspecto secundario. Ateromatosis aórtica. Bocio. Pequeña hernia hiatal.